TC de tórax

Antecedentes: Neumonía por COVID. TEP. Se dispone de estudios previos, incluido un AngioTC del 25.6.20 Hallazgos Árbol traqueo bronquial principal permeable Pulmones adecuadamente insuflados. Significativa disminución de densidad de las opacidades en todos los lóbulos pulmonares, conservando su distribución. Escasas zonas de distorisión de la arquitectura pulmonar en el LSD y LID. No se observan nódulos sospechosos Superficies pleurales y pericárdicas sin alteraciones Corazón de tamaño normal Grandes vasos mediastínicos de calibre y trayectos normales. El tronco de la arteria pulmonar mide 30 mm, normal. Linfonodos mediastínicos sin cambios. Lesión ósea lítica de bordes bien definidos en cabeza humeral derecha, con una matríz en vidrio esmerilado, sin reacción perióstica ni extensión a partes blandas con ma

Impresión:
Hallazgos pulmonares sugerentes de neumonía viral en evolución. No es posible precisar si el vidrio esmerilado que persiste corresponde a lesión residual permanente o en regrsión. . Lesión ósea lítica en cabeza humeral derecha, de aspecto no agresivo, posiblemente displasia fibrosa. Se recomienda evaluar dirigidamente.